INFORME DE TC DE TÓRAX
HALLAZGOS: El tronco y las ramas de la arteria pulmonar son de calibre normal, hay un defecto lineal compatible con trombo antiguo recanalizado en la arteria pulmonar izquierda. No hay imágenes de trombos recientes. Corazón de tamaño normal, sin dilatación del ventrículo derecho. No hay adenopatías mediastínicas hiliares ni supraclaviculares. No se observan focos de condensación ni nódulos sospechosos. Quistes de aspecto enfisematoso.
IMPRESIÓN DIAGNÓSTICA: Signos sugerentes de trombosis antigua recanalizada en rama interlobar izquierda de la arteria pulmonar. No hay evidencias de tromboembolismo reciente.